Tomografía computada de tórax

Descripción de hallazgos:
Ateromatosis cálcica de la aorta y de sus ramas principales. Se observa aneurisma de la aorta ascendente, arco aórtico y aorta descendente, alcanzando 50 mm de diámetro máximo a nivel de la aorta descendente. En el aspecto inferior del arco aórtico se observa una placa ateromatosa parcialmente calcificada, de 20 mm de longitud, con una úlcera que compromete su espesor en forma prácticamente completa. No se observa formación aneurismática sacular a este nivel.No se observa cambios en la densidad del tejido adiposo adyacente ni extravasación de contraste. En la aorta descendente existe un trombo mural. Los diámetros de la aorta torácica son los siguientes: · Plano valvular aórtico: 24 mm. · Porción sinusal: 31 mm. · Unión sino-tubular: 25 mm · Aorta ascendente: 42 mm. · Arco aórtico transverso: 35 mm. · Aorta descendente: 50 mm. Troncos supraaórticos permeables. Ateromatosis cálcica de arterias coronarias. Tronco de la arteria pulmonar de 28 mm de diámetro. Corazón levemente aumentado de tamaño. No se observa derrame pericárdico. Adenopatías paratraqueales inferiores de hasta 20 mm y paraaórtica de 15 mm. No se observa derrame pleural. Árbol traqueo-bronquial principal permeable. Opacidades pulmonares reticulares bilaterales asociadas a bronquiolectasias por tracción y líneas parenquimatosas irregulares, de predominio periférico, mayores en las bases pulmonares, donde se asocian a panal de abejas. Esqueleto torácico sin lesiones. Pequeña hernia hiatal por deslizamiento. Nódulo tiroídeo izquierdo de 35 mm. Múltiples cálculos calcificados a nivel de la vesícula biliar.

Impresión diagnóstica:
Aneurisma de aorta torácica, comprometiendo aorta ascendente, arco aórtico y aorta descendente, con trombo mural a nivel de la aorta descendente. Placa ateromatosa con úlcera de espesor prácticamente completo a nivel del arco aórtico, que puede corresponder a úlcera aterosclerótica penetrante. Ateromatosis cálcica aórtica y de arterias coronarias. Enfermedad pulmonar fibrosa, con características de UIP. Nódulo tiroídeo izquierdo. Pequeña hernia hiatal por deslizamiento. Colelitiasis.